Tomografía computada de tórax
Hallazgos: Examen técnicamente adecuado, con buena opacificación de la arteria pulmonar y sus ramas. La imagen de trombo en rama segmentaria del LSD identificada en examen previo ya no es visible. Pequeño defecto en bifurcación de ramas segmentarias del lóbulo inferior derecho. Tronco de la arteria pulmonar de calibre en rango normal (29 mm). Cardiomegalia leve. Leve crecimiento del VD con respecto a tomografía computada previa. Pericardio sin alteraciones. Ateromatosis cálcica aórtica y de vasos coronarios. No se observan linfonodos mediastínicos aumentados de tamaño. Linfonodos calcificados en grupos hiliar derecho, subaórtico y paratraqueal derecho. Ascenso hemidiafragma izquierdo. Árbol traqueo-bronquial principal permeable. No se observa imágenes de condensación. Bandas atelectásicas lingulares y en segmentos posteriores de ambos lóbulos inferiores. Nódulos pulmonares calcificados hasta 5 mm, sin cambios. Engrosamiento apical pleural bilateral, mayor a derecha, de aspecto cicatricial. Esqueleto torácico sin lesiones traumáticas ni infiltrativas evidentes. Imagen nodular hipodensa en lóbulo tiroideo derecho.
Impresión: Trombo en rama segmentaria del LID y resolución de la imagen de trombo segmentario del LSD. Crecimiento del VD. Ateromatosis coronaria y aórtica.